Informe de TC de tórax
Hallazgos: Examen técnicamente adecuado, con buena opacificación de la arteria pulmonar y sus ramas. No se observan defectos de llene en el árbol arterial pulmonar compatibles con trombos. Tronco de la arteria pulmonar de 27 mm de diámetro. Corazón de tamaño levemente aumentado, con relación VD/VI < 1. Prótesis valvular mitral. No se observa derrame pericárdico. Aorta de calibre normal, con calcificaciones parietales. No se observan linfonodos mediastínicos ni hiliares aumentados de tamaño. Leve derrame pleural izquierdo y cisural derecho. Árbol traqueo-bronquial principal permeable. Discreto egrosamiento intersticial peribronquial difuso, periferico. Pulmones sin imágenes de condensación. Hay engrosamiento de cisuras y septal predominantemente en lóbulos inferiores. Suturas de estereotomías indemnes.
Impresión diagnóstica: Examen sin evidencia de tromboembolismo pulmonar. Algunos signos de edema intersticial pulmonar. Leve derrame pleural izquierdo y cisural derecho. Leve cardiomegalia. Ateromatosis cálcica de la aorta.